Descripción de hallazgos:
Examen técnicamente adecuado, con buena opacificación de la arteria pulmonar y sus ramas. No se observan defectos de lleno en el árbol arterial pulmonar compatibles con trombos. Tronco de la arteria pulmonar de 29 mm de diámetro. Cámaras cardíacas y de tamaño conservado, con relación VD/VI < 1. Grandes vasos mediastínicos sin alteraciones. Placas calcificadas marginales en aorta ascendente, descendente, arterias coronarias y vasos supra aórticos. Leve a moderado derrame pleural bilateral, mayor a derecha. Pericardio sin alteraciones. Árbol traqueobronquial principal permeable. Pequeñas bandas atelectásicas subsegmentarias bibasales. Leve enfisema paraseptal. No identifico focos de condensación ni nódulos pulmonares mayores de 5 mm. No se observan linfonodos mediastínicos aumentado de tamaño. Esqueleto torácico sin lesiones traumáticas ni infiltrativas evidentes.

Impresión:
Examen sin evidencias de tromboembolismo pulmonar. Leve moderado derrame pleural bilateral, mayor a derecha. Finas bandas atelectásicas bibasales. Leve enfisema paraseptal.